INFORME DE TC DE TÓRAX

HALLAZGOS:
Árbol traqueo-bronquial principal permeable. Pulmones sin imágenes de condensación. Resolución casi total de los signos de edema pulmonar, persistiendo tenues opacidades en vidrio esmerilado peribroncovasculares. Los nódulos sólidos visualizados en el segmento apicoposterior del lóbulo superior izquierdo presentan menor tamaño y densidad (imagen 96 y 142). Lo mismo ocurre con un nódulo visualizado en el segmento superior del lóbulo inferior derecho (imagen 139). Resolución del derrame pleural bilateral. Corazón de tamaño normal. Pericardio sin alteraciones Grandes vasos mediastínicos de trayecto y calibre normales. No se observan linfonodos mediastínicos aumentados de tamaño. Esqueleto torácico sin lesiones infiltrativas ni traumáticas. Catéter venoso de inserción periférica derecha con extremo en vena cava superior.

IMPRESIÓN:
Resolución casi total de los signos de edema pulmonar. Disminución de tamaño y densidad de los nódulos pulmonares.